TC de tórax

Descripción de hallazgos:
Se observa defectos de llene en rama subsegmentaria de la arteria pulmonar para el segmento posterior del lóbulo superior derecho compatible con trombos. Tronco de la arteria pulmonar de 23 mm de diámetro. Cámaras cardiacas de tamaño conservado, con relación VD/VI < 1. Placas ateromatosas calcificadas aórticas y en troncos supraaórticos. Adenopatía hiliar derecha de 13mm. No se observan linfonodos mediastínicos aumentados de tamaño. Superficies pleurales y pericardio sin alteraciones. Árbol traqueo-bronquial principal permeable. Moderado enfisema paraseptal y centrolobulillar bilateral. Nódulos pulmonares centrolobulillares bilaterales de predominio en las bases, algunos en árbol en brote, de posible origen inflamatorio-infeccioso. Nódulo pulmonar espiculado de 14mm en el segmento basal anterior del lóbulo inferior derecho (imagen 190) de aspecto sospechoso. Esqueleto torácico sin lesiones traumáticas ni infiltrativas evidentes. Nódulo tiroideo derecho hipodenso de 10mm. Lesiones focales hepáticas hipodensas sugerentes de quistes y dilatación de la vía biliar intrahepática que se sugieren estudiar dirigidamente.

Impresión:
Defecto de llene parcial en rama subsegmentaria del segmento posterior del lóbulo superior derecho, que podria estar en contexto de tromboembolismo, sin signos de sobrecarga ventricular derecha. Nódulo pulmonar espiculado en el del lóbulo inferior derecho de aspecto sospechoso. Adenopatía hiliar derecha. Nódulos pulmonares centrolobulillares bilaterales de posible origen inflamatorio-infeccioso. Enfisema paraseptal y centrolobulillar moderado. Nódulo tiroideo derecho. Ateromatosis aórtica y de troncos supraaórticos.